TC de tórax

Hallazgos:
Aorta torácica de calibre normal, permeable, sin imágenes parietales hiperdensas ni flap de disección. Presenta algunas placas de ateroma parietales parcialmente calcificadas. Orígenes de los troncos supraaórticos permeables y de calibre normal. Tronco arterial pulmonar y sus ramas de calibre normal, sin defectos de llene en su lumen. Corazón de tamaño normal. No se observa derrame pericárdico. No se observa engrosamiento ni derrame pleural. Vía aérea principal permeable. Atelectasias bibasales subsegmentarias. No se observa focos de condensación ni nódulos pulmonares sospechosos. Quiste subpleural de 14 mm en el segmento superior del lóbulo inferior derecho. Esqueleto torácico sin lesiones destructivas.

Impresión diagnóstica:
Examen sin evidencia de síndrome aórtico agudo. Atelectasias bibasales subsegmentarias.